Tomografía computada de tórax

Descripción de hallazgos:
Árbol traqueo-bronquial principal permeable con alguna secreciones el tráquea, bronquios segmentarios y subsegmentarios. No se observa focos de condensación. Enfermedad pulmonar difusa caracterizada por opacidades en esmerilado distribución parcheada, en relación a zonas de enfisema paraseptal y centrolobulillar moderado e imágenes quísticas pulmonares, que se acompaña de retículo de distribución subpleural de predominio en lóbulos inferiores, bronquiectasias y bronquiolectasias por tracción y algunos focos de panal en región posterior de los lóbulos inferiores y segmentos apicales de los lóbulos superiores, con escaso compromiso de los senos costofrénicos. Algunos nódulos sólidos subpleurales y pericisurales poligonales, el mayor de hasta 9 mm (imágenes 42, 58, 120, 141, 152), que pueden corresponder a linfonodos. Opacidades nodulares focales en el lóbulo superior derecho, la mayor de 10 mm en el segmento apical (imagen 43). Superficies pleurales y pericardio sin alteraciones. Corazón de tamaño normal. Grandes vasos mediastínicos de calibre y trayecto normales. teromatosis aortica. No se observa linfonodos mediastínicos aumentados de tamaño. Esqueleto torácico sin lesiones traumáticas ni infiltrativas evidentes.

Impresión diagnóstica:
Enfisema moderado y enfermedad pulmonar intersticial difusa, con a algunos elementos de fibrosis, posiblemente relacionada a hábito tabáquico. Nódulos pulmonares bilaterales y opacidades nodulares focales del lóbulo superior derecho, de naturaleza indeterminada. Ateromatosis aortica.